TC DE TÓRAX

Antecedentes clínicos: Control derrame pleural y pericárdico. Se compara con estudio realizado el 31-07-2019. Hallazgos Vía aérea principal permeable. Similar cuantía del derrame pleural de forma bilateral, mayor a derecha, no se observa signos de loculación. Han aumentado las atelectasias de los lóbulos medio e inferior derecho. También hay atelectasia parcial del lóbulo inferior izquierdo. No se identifica neumotórax. No han aparecido nódulos pulmonares de aspecto sospechoso. Grandes vasos mediastínicos de calibre normal. Corazón de tamaño normal. Persiste moderado derrame pericárdico. Calcificaciones en arterias coronarias. No se observan linfonodos mediastínicos ni hiliares aumentados de tamaño. Linfonodo calcificado hiliar izquierdo. Esqueleto óseo sin lesiones de aspecto infiltrativo. Signos de edema del tejido adiposo subcutáneo en pared toracoabdominal. Colelitiasis y sobredistensión vesicular. Nódulo suprarrenal derecho ya descrito en examen previo.

IMPRESIÓN:
Derrame pleural bilateral, moderado, mayor a derecha, sin variaciones significativas. Persistencia del moderado derrame pericárdico. Aumento de las atelectasias bilaterales. Ateromatosis coronaria.